HALLAZGOS: Árbol tráqueo-bronquial principal permeable, con leve engrosamiento de la pared anterior de la tráquea, sin cambios. Persisten la opacidades reticulares visualizadas en estudios anteriores, sin cambios significativos. No se observan imágenes de condensación. Nódulo de 6 mm en segmento anterior del lóbulo superior izquierdo (imagen 43) sin cambios. Atelectasias subsegmentarias en lóbulo medio. Superficies pleurales y pericardio sin alteraciones. Corazón de tamaño normal. Aumento de calibre de la arteria pulmonar, de 32 mm, sin cambios. Ateromatosis aortocoronaria. Catéter de reservorio en zona pectoral derecha con su extremo en la aurícula derecha. No se observan linfonodos mediastínicos aumentados de tamaño. No se observan lesiones óseas torácicas infiltrativas.
IMPRESIÓN: Nódulo en el lóbulo superior izquierdo sin cambios en comparación a examen previo. Signos de enfermedad pulmonar intersticial sin cambios en los controles. Resto del examen sin cambios significativos.